Informe de TC de tórax
Descripción de hallazgos: Tráquea y árbol bronquial principal permeables, sin alteraciones. Nódulos subsólidos de 5 mm en lóbulo superior derecho (imagen 104), y en lóbulo inferior derecho (imagen 190). Bandas atelectásicas bibasales. No se observan engrosamientos pleurales significativos, derrame pleural ni neumotórax. Cisura accesoria para la vena ácigos apical derecha. Vasos mediastínicos de trayecto y calibre conservado. El tronco de la arteria pulmonar mide 24 mm. Ateromatosis calcificada del arco aórtico. Corazón de tamaño normal. Calcificaciones en las arterias coronarias. Pericardio sin alteraciones. Esófago sin alteraciones. No se observan linfonodos mediastínicos aumentados de tamaño. Espondilosis dorsal. No se observan lesiones óseas agresivas.
Impresión: Nódulos pulmonares sub sólidos de naturaleza indeterminada. Se sugiere controlar. Ateromatosis calcificada del arco aórtico.